Tomografía computada de tórax

Hallazgos:
En el lóbulo superior izquierdo se observa una masa central cavitada de aspecto neoplásico que mide 7,3 x 5,9 cm. Esta masa contacta ampliamente con el mediastino y muestra signos de invasión del tejido adiposo. Rodea ampliamente el bronquio para el lóbulo superior izquierdo, disminuyendo de calibre del bronquio para el segmento ápico posterior y anterior así como también el segmento lingular superior. La vena pulmonar superior izquierda está invadida por la tumoración así como también la arteria pulmonar izquierda para los segmentos lingular y el lóbulo inferior izquierdo. La arteria pulmonar principal izquierda se encuentra rodeada por la lesión, sin evidentes signos de invasión. Leve a moderado derrame pleural izquierdo. No se observan engrosamientos irregulares o nodulares de la pleura. Adenopatía de aspecto metastásico de 2,1 cm subcarinal, con centro necrótico, asociado a otros nódulos linfáticos de menor tamaño adyacente. Adenopatía para esofágico de 1 cm de diámetro. Leve a moderado neumotórax izquierdo. En el pulmón derecho no se observan nódulos ni signos de compromiso intersticial. Corazón de tamaño normal, que contacta la lesión descrita en la región inferior sin imágenes de invasión de este.

Impresión:
Masa cavitada de aspecto neoplásico en el lóbulo inferior izquierdo con signos de invasión de la vena pulmonar superior izquierda, los bronquios para el lóbulo superior y la arteria pulmonar inferior izquierda. Adenopatía metastásica subcarinal. Derrame pleural izquierdo. Neumotórax izquierdo.